Tomografía computada de tórax
Hallazgos: Árbol tráqueo-bronquial principal permeable. Grandes vasos mediastínicos de trayecto y calibre normal. Pulmones bien insuflados, con persistencia del patrón reticular bibasal, compatible con fibrosis. También se observa una zona aislada de fibrosis periférica en los segmentos anteriores de los lóbulos superiores. Han aparecido pequeñas áreas de atenuación en vidrio esmerilado en ambos lóbulos superiores y segmento superior del lóbulo inferior derecho. En los lóbulos inferiores, particularmente en el derecho, se observa algunos lobulillos de mayor transparencia. Pequeños nódulos bilaterales sin cambios respecto a examen previo. No se observan focos de condensación. No se observa derrame pleural ni neumotórax. No se observa linfonodos mediastínicos aumentados de tamaño. Silueta cardiomediastínica de tamaño normal
Impresión: Enfermedad pulmonar intersticial con signos de fibrosis, con aparición de algunos focos de atenuación en vidrio esmerilado que sugieren enfermedad activa. La presencia de lobulillos hipertransparentes permite incluir en el diagnóstico diferencial neumonitis por hipersensibilidad. Pequeños nódulos pulmonares bilaterales sin cambios en relación a examen previo.